Tomografía computada de tórax

Descripción de hallazgos:
Árbol traqueo-bronquial principal permeable. Pulmones sin imágenes de condensación. El pequeño nódulo descrito en el segmento anterior del lóbulo superior izquierdo, actualmente mide 2 mm (im 52, antes de 3 mm). Otro pequeño nódulo de 2 mm en el segmento apicoposterior del mismo lóbulo (im 43) tampoco muestra variaciones. No han aparecido nuevos nódulos. Superficies pleurales y pericardio sin alteraciones. Corazón de tamaño normal. Grandes vasos mediastínicos de trayecto y calibre normales. El tronco de la arteria pulmonar mide 27. No se observan linfonodos mediastínicos aumentados de tamaño. Reservorio de quimioterapia en región pectoral derecha, con extremo de catéter en vena cava superior. Esqueleto torácico sin lesiones de aspecto agresivo.

Impresión diagnóstica:
Pequeño nódulo en el lóbulo superior izquierdo, de menor tamaño que en estudio previo.